Tomografía computada de tórax
Hallazgos: Árbol traqueo-bronquial principal permeable. Masa pulmonar redondeada, de bordes bien definidos, que mide 31 x 26 mm (imagen 82, serie 4) en el segmento apicoposterior del lóbulo superior izquierdo, que presenta realce heterogéneo en fase contrastada, sin calcificaciones ni tejido adiposo macroscópico, que determina leve disminución de calibre de bronquio segmentario apicoposterior del lóbulo superior izquierdo y contacta la arteria del segmento anterior del mismo lóbulo, sin invadirlos. Dos nódulos calcificados en el segmento medial del lóbulo medio, que miden 8 mm (imagen 117) y 3 mm (imagen 143), benignos. Opacidades en vidrio esmerilado en los segmentos basales posteriores de los lóbulos inferiores, algo mayor a derecha, y, menor medida en el segmento basal lateral del lóbulo inferior derecho. No se observa linfonodos mediastínicos aumentados de tamaño. Linfonodo paratraqueal inferior derecho calcificado de 6 mm. Superficies pleurales y pericardio. Dilatación del tronco de la arteria pulmonar, mide 33 mm, restantes vasos mediastínicos de trayecto calibre normal. Ateromatosis aórtica. Corazón de tamaño normal. No se observa lesiones óseas de aspecto agresivo.
Impresión: Masa pulmonar en lóbulo superior izquierdo, de aspecto neoplásico, de mayor tamaño según lo descrito en informe previo. Opacidades en vidrio esmerilado en lóbulos inferiores, de aspecto inflamatorio. Dilatación del tronco arteria pulmonar. Ateromatosis aórtica.